Descripción de hallazgos:
Árbol traqueo-bronquial principal permeable. No se observan imágenes de condensación. Atelectasias subsegmentarias lineales bibasales. Discreto retículo subpleural en ambos lóbulos inferiores, predominantemente sus segmentos superiores. En el LSI se observa banda parenquimatosa que corresponde a una atelectasia subsegmentaria o lesión cicatricial que se asocia a dos imágenes nodulares alargadas, la mayor de ellas mide 15 mm, de contornos bien delimitados. No se observan otras imágenes nodulares mayores de 4 mm. Tenue patrón en mosaico del parénquima en las regiones superiores. No se observa derrame pleural ni pericárdico. Leve engrosamiento pericárdico focal, de 2 mm, el aspecto anterior del ventrículo derecho. Corazón aumentado de tamaño, principalmente a expensas de crecimiento auricular izquierdo. También se observa hipertrofia ventricular izquierda. Calcificaciones de la válvula aórtica y el anillo de la válvula mitral. Dilatación del tronco de la arteria pulmonar, mide 34 mm. Ateromatosis calcificada aortocoronaria y de vasos supraaórticos. Múltiples linfonodos mediastínicos e hiliares aumentados de tamaño de hasta 12 mm. Fractura de los arcos costales de la 10ª y 11ª costillas derechas de aspecto reciente. Cambios degenerativos de la columna dorsal. Artropatía glenohumeral mayor derecha. Hernia hiatal por deslizamiento. Nódulo hipodenso en el lóbulo tiroideo derecho de 20 mm. Nódulo suprarrenal derecho de 28 mm compatible con adenoma. Quiste renal izquierda

Impresión diagnóstica:
No se observan hallazgos categóricos de una enfermedad de la vía aérea. El tenue patrón en mosaico pudiera estar relacionado con algún grado de obstrucción bronquial. Signos de valvulopatía aórtica. Hipertrofia ventricular izquierda. Dilatación de arteria pulmonar. Adenopatías hiliares y mediastínicas bilaterales, inespecíficas. Ateromatosis aortocoronaria y de vasos supraaórticos. Fracturas costales derechas. Hernia hiatal. Nódulo tiroideo derecho.